TC DE TÓRAX
HALLAZGOS: Vena yugular derecha permeable y tronco venoso braquiocefálico derecho permeables. Vena subclavia derecha ocluida Vena yugular izquierda filiforme en su mitad inferior. Tronco venoso braquiocefálica izquierdo filiforme. Vena subclavia izquierda permeable, drenal hacia el sistema ácigos a través de la vena intercostal superior izquierda. Catéter venoso central yugular derecho con extremo distal en atrio derecho. Trombo y estenosisi pericatéter en la porción yugular inferior. Estenosis significativa de la unión cavoatrial, sin cambios. Múltiples colaterales venosas en pared torácica, perivertebrales, mamarias internas y del sistema ácigos. Vena ácigos de gran calibre, permeable. Prótesis vascular subcutánea de la pared torácica, sin flujo. Tráquea y bronquios principales permeables. Focos de condensación multilobares, de predominio peribroncovascular, que comprometen menos del 70% del parénquima pulmonar. Nódulo de 3 mm, completamente calcificada, basal derecho, de características benignas. No se observa derrame pleural ni pericárdico. Corazón de tamaño normal. Aorta y sus ramas permeables, de calibre conservado. Adenopatías paratraqueal superior derecha, hiliar izquierda, paravertebral derecha.
IMPRESIÓN: Neumonía multifocal compatible con infección por SARS-CoV 2 en organización. Adenopatías mediastínica, hiliar y paravertebrales, inespecíficas. Estenosis yugular izquierda y de tronco venoso braquiocefálico izquierdo. Oclusion vena sublcavia derecha. Estenosis pericatéter yugular derecho y de la unión cavo atrial. Trombosis pericatéter yugular derecho. Trombosis completa de la prótesis vascular torácica. Múltiples colaterales permeables según lo descrito.